INFORME DE TC DE TÓRAX
HALLAZGOS: Árbol traqueo-bronquial principal permeable. Pulmones adecuadamente insuflados, sin imágenes de condensación ni nódulos mayores de 4 mm. Superficies pleurales y pericardio sin alteraciones. Corazón de tamaño normal. Grandes vasos mediastínicos de calibre normal. No se observan linfonodos mediastínicos aumentados de tamaño. Esqueleto torácico sin lesiones traumáticas evidentes. Herida dorsal izquierda, asociada a enfisema de las partes blandas del hemitórax superior y cervical posterior a izquierda, sin cuerpos extraños radiopacos ni colecciones.
IMPRESIÓN: Herida dorsal izquierda con enfisema de las partes blandas del hemitórax superior y cervical posterior a izquierda.